Tomografía computada de tórax
Hallazgos: Árbol tráqueo-bronquial principal permeable. Grandes vasos mediastínicos de trayecto y calibre normal. Pulmones bien insuflados, sin sombras de condensación. En el vértice del segmento apicoposterior del lóbulo superior izquierdo se observa un nódulo de 4,5 mm de diámetro. No se observa derrame pleural. No se observa linfonodos mediastínicos aumentados de tamaño. Corazón de tamaño normal.
Impresión diagnóstica: Pequeño nódulo pulmonar de naturaleza indeterminada en el lobulo superior izquierdo.